TC de tórax

Hallazgos:
Tráquea y bronquios principales permeables. No se observa focos de condensación pulmonar. Tampoco han aparecido nódulos pulmonares sospechosos. Atelectasias subsegmentarias en lóbulo medio y língula. Superficie pleural y pericárdica sin alteraciones. Corazón de tamaño normal. Grandes vasos mediastínicos de calibre y trayecto normales. No se observa linfonodos mediastínicos ni hiliares aumentados de tamaño. No se observa lesiones óseas traumáticas ni de aspecto agresivo.

Impresión:
Examen sin evidencia diseminación torácica de primario conocido.